Informe de TC de tórax
Hallazgos: Vía aérea central permeable. Opacidad focal en vidrio esmerilado en el lóbulo superior derecho, de aproximadamente 36 mm de diámetro. En el segmento apical de este lóbulo se identifica otra pequeña área de atenuación en vidrio esmerilado mal definida de 8 mm de diámetro. Banda densa de aspecto atelectásico en el segmento lingular inferior, que adopta una forma nodular hacia su extremo inferior. Linfonodos mediastínicos menores de milímetros en la eje menor, algunos calcificado. Cardiomegalia global. Las cables izquierda provoca compresión de bronquio del lóbulo inferior izquierdo. Nódulo calcificado en la periferia del segmento anterior de lóbulo superior izquierdo. Calcificaciones en arteria coronaria. Aorta y arteria pulmonar de calibre normal. Todo caso se trata de aórtica. Para Derrame pleural derecho laminar. Dispositivo marcapasos en región pectoral izquierda. Electrodo en VD.
Impresión diagnóstica: Opacidad focal en vidrio esmerilado del lóbulo superior derecho. Se sugiere control en plazo de 1-3 meses. Si persiste debe considerarse lesión sospechosa de malignidad. Cardiomegalia global. Derrame pleural derecho laminar.